TC de tórax

Descripción de hallazgos:
Árbol traqueo-bronquial principal permeable. Bronquiectasias cilíndricas en lóbulos inferiores e impactaciones mucosas de la vía aérea distal. Enfisema paraseptal y centrolobulillar de predominio apical bilateral. Tenues opacidades reticulares subpleurales bibasales mayor a derecha, con algunas bronquiolectasias por tracción.. No se observa imágenes de condensación. No se observa nódulos sospechosos. No se observa derrame pleural. Pericardio sin alteraciones. Corazón de tamaño aumentado. Grandes vasos mediastínicos de trayecto y calibre normales. Tronco de arteria pulmonar de calibre normal. Aorta ascendente mide 40 mm. Ateromatosis calcificada aortica, de vasos supraaórticos y coronaria. No se observan linfonodos mediastínicos aumentados de tamaño. Esqueleto torácico sin lesiones destructivas y/o infiltrativas. Signos degenerativos de columna dorsal. Dispositivo de marcapasos con electrodos en ventrículo derecho y aurícula derecha.

Impresión:
Enfisema pulmonar. Bronquiectasias bibasales. Cambios fibróticos pulmonares leves. Cardiomegalia. Ateromatosis calcificada aortica, supraaórtica y coronaria.